Tomografía computada de tórax
Hallazgos: Árbol tráqueo-bronquial principal permeable. Tubo traqueal bien posicionado. Focos de condensación bibasales asociado a disminución de volumen de ambos lóbulos inferiores, que en base pulmonar derecha impresiona de menor cuantía que en examen previo. Dos sondas enterales con extremos distales en abdomen. Vía venosa central yugular derecha con extremo distal en aurícula derecha. Grandes vasos mediastínicos de trayecto y calibre normal. Bandas atelectásicas lingulares. Leve derrame pleural bilateral. Múltiples linfonodos mediastínicos menores a 10 mm. Corazón de tamaño normal.
Impresión diagnóstica: Focos de condensación-atelectasias en ambos lóbulos inferiores, que impresiona de menor cuantía en comparación a examen previo. Leve derrame pleural bilateral.